Hallazgos:
Tráquea y bronquios principales permeables. Grandes vasos del mediastino permeables. El tronco arterial pulmonar mide 31 mm. No se observa focos de condensación. ni nódulos pulmonares sospechosos. Patrón intersticial pulmonar bilateral de predominio basal, caracterizado por retículo de distribución periférica, asociado a bronquiolectasias por tracción, sin cambios significativos. No se observa panalización. Se han definido algunos quistes pulmonares periféricos en el segmento superior del lóbulo inferior derecho. No se identifica derrame pleural. Calcificaciones parietales aórticas, en troncos supraaórticos y en arterias coronarias sin cambios. Corazón de tamaño normal. No se observa derrame pericárdico. Linfonodos mediastínicos paratraqueales inferiores bilaterales, subaórticos e hiliares bilaterales, que han aumentado de tamaño hasta 20 mm ( vs 16 mm en estudio previo). Esqueleto torácico sin lesiones infiltrativas. Cambios degenerativos en columna dorsal, disminución de altura de cuerpo vertebral L1, sin cambios. Pequeña hernia hiatal por deslizamiento, sin cambios.

Impresión diagnóstica:
Enfermedad pulmonar intersticial difusa con fibrosis, con patrón consistente con UIP, estable. Adenopatías mediastínicas e hiliares bilaterales, que han aumentado discretamente de tamaño. Ateromatosis aortica y coronaria. Pequeña hernia hiatal. Aumento de calibre de la arteria pulmonar.